Informe de TC de tórax
Hallazgos: Vía aérea principal permeable. Pequeño traqueocele a derecha. Bronquiectasias focales asociadas a leve engrosamiento de la pared bronquial en el LSD. Bronquiectasias por tracción y lesión quística en el segmento basal medial del LID. No se observa focos de condensación. Atelectasias subsegmentarias de las regiones posteriores de ambos lóbulos inferiores. Nódulos pulmonares sólidos de 4 mm de diámetro (imágenes 58 y 64) y subsólido de 7 mm de diámetro (imágen 52) en el LM. Superficies pleurales sin alteraciones. No se observa derrrame pericárdico. Elementos de sutura metálica en región pre-cardíaca. Corazón aumentado de tamaño, particularmente de la aurícula izquierda. Válvula mitral protésica. Gruesas calcificaciones en la válvula aórtica. El tronco de la arteria pulmonar mide 29 mm. Placas de ateroma calcificadas en el arco aórtico y región posterior de aorta ascendente distal. No se observa adenopatías mediastínicas. En imágenes de abdomen superior se observa clips de colecistectomía y quistes hepáticos de aspecto simple.
Impresión diagnóstica: Nódulos pulmonares en el lóbulo medio de naturaleza indeterminada. Bronquiectasias aisladas en el lóbulo superior e inferior derecho. Cardiomegalia. Valvulopatía aórtica.